Informe de TC de tórax
Descripción de hallazgos: Vía aérea principal permeable. Áreas de vidrio esmerilado peribroncovasculares, de predominio en lóbulos inferiores, asociado a bronquiectasias y bronquiolectasias por tracción, engrosamiento septal en bases. Patrón atenuación en mosaico en lóbulo medio, lóbulo superior derecho y lóbulos inferiores, que sugieren atrapamiento aéreo. Escasas imágenes de enfisema. No se observan focos de condensación. Nódulo de 6 mm en el lóbulo inferior izquierdo (imagen 213) Superficie pleural y pericardio sin alteraciones. Tronco de arteria pulmonar dilatado, mide 33 mm de diámetro. Aorta y vasos supraaórticos de calibre conservado, con placas de ateromatosis cálcica. Calcificación de arterias coronarias. Corazón de tamaño normal Adenopatía paratraqueal inferior derecha de 11 mm. Nódulos tiroideos bilaterales con calcificaciones. Espondilosis dorsal. No se observan lesiones óseas destructivas en el esqueleto torácico. Lesión exofítica de apariencia quística en polo superior del riñón derecho.
Impresión: Enfermedad pulmonar intersticial con algunos elementos de fibrosis, con patrón indeterminado. Hallazgos sugerentes de atrapamiento aéreo. Pequeño nódulo en el lóbulo inferior izquierdo inespecífico. Aumento calibre de la arteria pulmonar. Ateromatosis aórtica y coronaria.